TC DE TÓRAX
DESCRIPCIÓN DE HALLAZGOS: Tráquea y bronquios fuentes permeables. Grandes vasos mediastínicos de calibre y trayecto conservado. Pulmones bien insuflados. No se observan condensaciones ni nódulos. No se observa derrame pleural ni neumotórax. No se observan linfonodos mediastínicos aumentados de tamaño. Corazón de tamaño conservado. Calcificaciones parietales a nivel del arco aórtico, aorta descendente y coronarias.
IMPRESIÓN DIAGNÓSTICA: Ateromatosis cálcica de la aorta y arterias coronarias.